TC de tórax
Descripción de hallazgos: Árbol tráqueo bronquial principal permeable, con engrosamiento difuso de las paredes bronquiales. Ocupación por contenido hipodenso de los bronquio fuentes y lobares inferiores, posiblemente secreciones. Enfisema pulmonar centrolobulillar y paraseptal bilateral moderado. No se observan nódulos pulmonares sospechosos. Patrón de atenuación en mosaico pulmonar bilateral, especialmente en los lóbulos inferiores, con menor número de estructuras vasculares en las áreas hipodensas. Superficies pleurales y pericárdica sin alteraciones. Corazón de tamaño normal. Grandes vasos mediastínicos de calibre y trayecto conservado. Placas calcificadas aortocoronarias. No se observa linfonodos mediastínicos mayores de 10 mm de diámetro menor. Esqueleto torácico sin lesiones traumáticas ni destructivas evidentes. Cambios degenerativos de la columna torácica. Calcificación en el lumen vesicular. Pequeños nódulos hipodensos renales de aspecto quístico
Impresión: Signos sugerentes de bronquiolitis constrictiva. Enfisema pulmonar moderado. Ocupación bronquial bilateral probablemente por secreciones, según lo descrito. Ateromatosis aortocoronaria. Colelitiasis.